Hallazgos:
Árbol traqueo-bronquial principal permeable. Pequeña dilatación sacular del bronquio principal izquierdo, adyacente a su origen. Pulmones adecuadamente insuflados, sin imágenes de condensación. Nódulo calcificado en el segmento superior del lóbulo inferior izquierdo, benigno. No se observa nódulos sospechosos. Leve cantidad de enfisema centroacinar y parespatal bilateral. Superficies pleurales y pericardio sin alteraciones. Corazón de tamaño normal. Grandes vasos mediastínicos de trayecto y calibre normales. No se observa linfonodos mediastínicos aumentados de tamaño. Esqueleto torácico sin lesiones. Llama la atención menor calibre de la vena renal izquierda en su paso entre la aorta y la arteria mesentérica superior, donde el lumen es filiforme, lo que determina dilatación proximal de la vena renal y de la vena hemiácigos.

Impresión diagnóstica:
Enfisema pulmonar leve.